TC de tórax

Hallazgos:
Tráquea y bronquios de calibre normal, permeables. Bandas atelectásicas bibasales. No se observa condensaciones ni nódulos sospechosos. Espacios pleurales con derrame laminar. Corazón levemente aumentado de tamaño. Arteria pulmonar aumentada de diámetro, de 36 mm. Calcificaciones en arterias coronarias. Aorta elongada, con múltiples placas de ateroma parcialmente calcificadas, varias de superficie irregular en el arco y aorta descendente, presenta varias dilataciones focales y una dilatación sacular del arco hacia la izquierda de 10 mm. No se visualiza adenopatías mediastínicas ni axilares. No se identifica lesiones óseas de carácter destructivo.

Impresión:
Examen sin evidencias de compromiso metastásico por su enfermedad de base. Dilatación de la arteria pulmonar. Importante ateromatosis aórtica. Calcificaciones en arterias coronarias.